Antecedentes clínicos de Ca colon. QT. Se dispone de tomografía computada de febrero de 2018. Hallazgos. Tráquea y bronquios de calibre normal. No se identifican lesiones nodulares pulmonares ni áreas de condensación. No se observa derrame pleural. Corazón de tamaño normal. Arteria pulmonar de calibre conservado. Aorta de calibre y trayecto normales. No se identifica adenopatías mediastínicas. No se identifica lesiones óseas de carácter destructivo. Costillas cervicales bilaterales, como variante anatómica, la derecha articula con el primer arco costal.
Impresión diagnóstica: Examen sin evidencias de compromiso metastásico por su enfermedad de base.